TC de tórax
Hallazgos: Árbol traqueo bronquial principal permeable. A nivel subdiafragmático izquierdo se observa una imagen sólida de contornos nodulares, con compromiso pleural y extensión al parénquima pulmonar, que contacta el fondo gástrico de aproximadamente 54 x 27 mm. No existe un claro plano de delimitación con el aspecto posterior del hemidiafragma izquierdo, por lo que no se puede descartar invasión. Persiste opacidad pulmonar focal de 15 mm. en el segmento posterior del lóbulo superior derecho, estable con respecto examen previo. Pequeño nódulo pulmonar derecho en el segmento anterior del lóbulo superior derecho, estable. Se observa estabilidad de la atelectasia redonda en el segmento lingular inferior y de la atelectasia subsegmentaria basal lateral izquierda. Grandes vasos mediastínicos de calibre y trayecto normal. La aorta ascendente mide 34 mm. y el tronco de la arteria pulmonar mide 20 mm. Corazón de tamaño normal. Pericardio fino. No se observa linfonodos mediastínicos aumentados de tamaño. Reservorio de quimioterapia y catéter con extremo distal en aurícula derecha Fractura antigua del sexto y séptico arco costal izquierdo en sus segmentos posteriores.
Impresión diagnóstica: Masa sub-frénica izquierda de aspecto neoplásico, el aspecto sugiere invasión diafragmática.. Pequeño nódulo pulmonar derecho y opacidad focal pulmonar ipsilateral estables. Atelectasia lingular sin cambios.